TC de tórax

Hallazgos:
Árbol traqueo-bronquial principal permeable. Pulmones sin imágenes de condensación. Dos opacidades en vidrio esmerilado mal delimitadas de 6 mm aproximadamente y dos nódulos sólidos menores a 3 mm en el segmento basal lateral del LID, inespecíficos. Leve derrame pleural bilateral, mayor a izquierda asociado a atelectasias pasivas subsegmentarias del LID y del LII. Pericardio sin alteraciones. Corazón de tamaño normal. El tronco de la arteria pulmonar mide 30 mm. Grandes vasos mediastínicos de trayecto y calibre normales. Placas de ateroma calcificadas en el arco aórtico. No se observan linfonodos mediastínicos aumentados de tamaño. Lesiones blásticas en cuerpos vertebrales, arcos costales y esternón.

Impresión:
Lesiones óseas osteoblásticas, sugerentes de lesiones secundarias. Leve derrame pleural bilateral, mayor a izquierda asociado a atelectasias pasivas subsegmentarias de ambos lóbulos inferiores. Ateromatosis de la aorta torácica. Examen sin hallazgos patológicos.